Tomografía computada de tórax

Hallazgos:
En mediastino e hilio derecho se observa un conglomerado de adenopatías de densidad homogénea y baja atenuación, que se extiende hasta la región subcarinal, comprometiendo el bronquio para el segmento anterior del lóbulo superior derecho y el bronquio para el lóbulo medio, con atelectasia del segmento medial de éste. Además la lesión compromete la arteria pulmonar derecha en su rama para los mismos segmentos previamente descritos. También hay compromiso de la vena pulmonar derecha superior. No se observa cambios significativos respecto a estudio previo. Resto del árbol tráqueo-bronquial principal permeable. Los focos de condensación en el lóbulo superior derecho han disminuido de tamaño. Engrosamiento septal interlobulillar del lóbulo superior derecho, de menor cuantía que en estudio previo. Derrame pleural derecho moderado, mayor que en estudio previo. Corazón de tamaño normal. Leve aumento del derrame pericárdico. Grandes vasos mediastínicos de trayecto y calibre normal. Calcificaciones del arco aórtico, coronarias y vasos supraaórticos Adenopatía supraclavicular derecha sin cambios. No se observan lesiones infiltrativas del esqueleto óseo.

Impresión:
Adenopatías mediastinícas e hiliares derechas de aspecto neoplásico, sin cambios. Disminución de los focos de condensación del lóbulo superior derecho. Derrame pleural derecha de leve mayor cuantía. Leve derrame pericárdico. Adenopatía supraclavicular derecha, sin cambios.